Tomografía computada de tórax

Hallazgos:
Aorta permeable. Dilatación de la raíz aórtica, con pérdida de la unión sinotubular, con aspecto de anuloectasia. Válvula aórtica tricúspide. También hay pérdida de la morfología del istmo aórtico, con discreta elongación del vaso a este nivel. Troncos supraaórticos permeables y de configuración habitual. El origen de las arterias coronarias es normal. Las medidas de la aorta en sístole son las siguientes: Segmento Medida (mm) Anillo valvular aórtico 27 x 21 Porción sinusal 44 x 40 x 39 Unión sino-tubular 34 x 32 Aorta ascendente proximal 27 x 30 Aorta ascendente distal 26 x 27 Arco aórtico transverso 23 x 24 Arco aórtico distal 21 x 22 Istmo 22 x 21 Aorta descendente 21 x 22 Aorta infradiafragmática 20 x 19 Aorta a la altura del tronco celíaco 19 x 20 Aorta a la altura de la arteria mesentérica superior 18 x 18 Aorta a la altura de las arterias renales 17 x 18 Aorta infrarrenal 17 x 18 Tronco de la arteria pulmonar de 25 mm de diámetro. Corazón de tamaño normal. Linfonodos mediastínicos de tamaño normal. Superficies pleurales y pericardio sin alteraciones. Presencia de escaso tejido tímico en el mediastino anterior. Árbol traqueo-bronquial principal permeable. Pulmones adecuadamente insuflados, sin imágenes de condensación. No se observa nódulos sospechosos mayores de 4 mm. Esqueleto torácico sin lesiones. Aumento difuso de amplitud del canal medular. Pequeña hernia hiatal por deslizamiento. Aneurisma sacular de la arteria renal derecha en su segmento distal, mide 13 x 8 mm, con un cuello de 4 mm. Vesícula con cálculos en su interior.

Impresión:
Dilatación de la raíz aórtica. Aneurisma de la arteria renal derecha. Colelitiasis. Pequeña hernia hiatal. Aumento de amplitud del canal medular, considerar ectasia dural en contexto de enfermedad de base.